TC de tórax
Descripción de hallazgos: Examen técnicamente adecuado, con buena opacificación de la arteria pulmonar y sus ramas. No se observan defectos de llene en el árbol arterial pulmonar compatibles con trombos. Tronco de la arteria pulmonar en rango normal-alto, mide 29 mm de diámetro. Corazón de tamaño aumentado, con relación VD/VI < 1 Grandes vasos mediastínicos sin alteraciones. Catéter venoso central derecho, con su extremo distal en vena cava superior. No se observan linfonodos mediastínicos aumentados de tamaño. Árbol traqueo-bronquial principal permeable. Engrosamiento del intersticio periférico en ambos lóbulos superiores caracterizado por patrón septal con algunos pequeños nódulos en su espesor, más evidentes a nivel apical izquierdo, donde también son visibles algunas opacidades nodulares en vidrio esmerilado. Leve derrame pleural bilateral, mayor a derecha, con condensación-atelectasia parcial de ambos lóbulos inferiores y lóbulo medio. Se observan también un foco de condensación en el lóbulo superior derecho. Pericardio sin alteraciones. Sonda enteral en esófago torácico con extremo distal a nivel del cuerpo gástrico. Esqueleto torácico sin lesiones.
Impresión diagnóstica: Examen sin evidencias de tromboembolismo pulmonar. Engrosamiento del intersticio axial en ambos ápices pulmonares. ¿congestión? ¿linfangitis? Correlacionar con antecedentes. Focos de condensación-atelectasia en segmentos basales bilaterales y apical derecho que impresionan en contexto de cuadro inflamatorio-infeccioso. Derrame pleural bilateral de leve cuantía.. Aumento del tamaño cardiaco.